INFORME DE TC DE TÓRAX

HALLAZGOS:
Árbol traqueo-bronquial principal permeable. Engrosamiento liso del intersticio peribroncovascular y periférico, asociado a algunos focos de vidrio esmerilado, en especial en bases pulmonares, Focos de condensación bibasales, mayor a izquierda, de aspecto atelectásico. Moderado derrame pleural bilateral, mayor a izquierda. Corazón aumentado de tamaño. Leve derrame pericárdico. Aumento de calibre de la arteria pulmonar, mide 33 mm. Resto de los grandes vasos mediastínicos de trayecto y calibre normales. Placas de ateroma calcificadas en aorta torácica, ramas supra aorticas y coronarias. Algunos linfonodos mediastínicos aumentados de tamaño, el mayor a nivel para traqueal inferior derecho, de hasta 13mm. Esqueleto torácico sin lesiones traumáticas ni infiltrativas evidentes. Lesión hipodensa, de aspecto quístico simple renal derecha de 56mm. Calcificaciones vasculares esplénicas, con imágenes saculares, de hasta 9 mm, sugerentes de aneursimas calcificados.

IMPRESIÓN DIAGNÓSTICA:
Los hallazgos son compatibles con edema pulmonar, asociado a focos de condensación atelectásicos bibasales y moderado derrame pleural bilateral, mayores a izquierda. Cardiomegalia. Leve derrame pericardico. Aumento de calibre de la arteria pulmonar, lo que puede traducir hipertensión pulmonar. Adenopatías mediastínicas, inespecíficas. Ateromatosis cálcica de aorta torácica, ramas supra aorticas y coronarias.